Tomografía computada de tórax
Hallazgos: Árbol tráqueo-bronquial principal de calibre normal y permeable. Pulmones bien insuflados, Focos de relleno alveolar de predominio en lóbulo inferior, presentes en periferia del segmento língula y en lóbulo superior izquierdo, asociado a áreas de árbol en brote. Multiples bronquiectasias cilíndricas y bronquioloectasias bilaterales con engrosamiento peribronquial e impactación mucosa distal. Bandas atelectasias bibasales No hay derrame pleural ni neumotórax. Dilatación de la raiz aórtica, mide 4 cm, troncos arteriales supra aorticos y arteria pulmonar de calibre normales Corazón aumentado de tamaño. No se observa linfonodos mediastínicos mayores a 10 mm.
Impresión: Focos de condensación compatibles con neumonia, asociado a multiples bronquiectasias con signos de impactacion mucosa. Dilatación de la raiz de la aorta.